Hallazgos: Árbol traqueo-bronquial permeable. No se identifican focos de condensación ni nódulos de aspecto sospechoso. Leve enfisema pulmonar paraseptal. Superficies pleurales y pericardio sin alteraciones. Corazón de tamaño normal. Grandes vasos mediastínicos permeables, de trayecto y calibre normal. No se identifican linfonodos mediastínicos mayores de 10 mm. Tampoco se observa nódulos y mediastínicos ni tejido tímico. No se observan lesiones óseas de aspecto sospechoso. Glándula tiroides levemente aumentada de tamaño, con pequeños nódulos hipodensos. Pequeña hernia hiatal por deslizamiento. Moderada cantidad líquido libre peritoneal, en contexto de peritoneodiálisis.
Impresión: Leve enfisema pulmonar. Bocio leve y nódulos tiroideos. Pequeña hernia hiatal.